Tomografía computada de tórax
Descripción de hallazgos: Cambios postquirúrgicos con prótesis mecánica valvular aórtica, y recambio de aorta ascendente por tubo de 30 mm. Material de hemostasia en torno al tubo protésico, sin evidencia de sangrado activo, ni pseudo aneurismas. Tubos de drenaje en mediastino anterior y medio, uno de ellos en estrecho contacto con la arteria CD. Otro tubo de drenaje en espacio pleural en la región anterior del lóbulo superior derecho. Leve neumomediastino. No se observa colecciones mediastínicas. Disección residual que compromete el arco y se extiende hasta la bifurcación de ilíaca común izquierda. Falso lumen completamente permeable. Compresión del lumen verdadero a nivel de unión toracoabdominal. No observo dilatación del segmento aórtico comprometido, que mide aproximadamente 30 mm a nivel del y itsmo, y 24 mm en la unión toracoabdominal. Tronco arterial braquiocefálico y carótida común izquierda se originan en el lumen falso, son permeables y no presentan disección. Subclavia izquierda se originan en el lumen verdadero, presenta disección, como flujo a distal. Orígenes y trayecto proximal de arterias coronarias permeables. No se observa derrame pericárdico. Corazón de tamaño normal. Mínimo derrame pleural y neumotórax bilateral. Tráquea y bronquios principales permeables. Extensa consolidación de ambos lóbulos inferiores y lóbulo medio. Alambres de esternotomía continuos. Catéter venoso yugular izquierdo con extremo distal en vena cava superior. Leve enfisema de partes blandas de la pared torácica y cervical inferior bilateral. Se obtuvo escasa opacificación del territorio arterial pulmonar, no observando tromboembolismo central.
Impresión: Cambios postquirúrgicos de recambio valvular aórtico, de aorta ascendente y reimplante de arterias coronarias. Disección residual que compromete el arco y hacia distal. Disección subclavia izquierda. Extensa consolidación de ambos lóbulos inferiores, leve derrame pleural.